Informe de TC de tórax

Hallazgos:
Vía aérea principal permeable. Respecto a estudio previo el compromiso pulmonar intersticial muestra disminución de las opacidades en vidrio esmerilado, las cuales mantienen similar distribución y predominio basal. Las bronquiectasias y bronquiolectasias por tracción se mantienen sin cambios. No han aparecido focos de condensación. No se observa panalización. No se identifican nódulos sospechosos. No se observa derrame pleural ni pericárdico. Grandes vasos mediastínicos de calibre normal. El tronco arterial pulmonar mide 27 mm. Corazón de tamaño normal. No se observa adenopatías en mediastino. Glándula tiroides aumentada de tamaño en forma difusa. Esqueleto torácico sin lesiones de carácter agresivo. Calcificación vertebral posterior intrarraquídea sin variaciones. Hernia hiatal por deslizamiento.

Impresión diagnóstica:
Disminución del compromiso pulmonar intersticial respecto a examen previo, principalmente determinado por menor vidrio esmerilado. Patrón tipo NSIP fibrosa. Bocio difuso. Hernia hiatal por deslizamiento.